TOMOGRAFÍA COMPUTADA DE TÓRAX
DESCRIPCIÓN DE HALLAZGOS: Múltiples quistes pulmonares bilaterales de morfología y pared irregulares, de distintos tamaños y que son más abundantes en lóbulos superiores. Los quistes de mayor de mayor tamaño miden aproximadamente 27 mm. También se aprecian numerosos nódulos pulmonares bilaterales de hasta 7 mm, muchos de los cuales muestran cavitación central, siendo particularmente más abundantes en el lóbulo inferior izquierdo. Neumotórax laminar derecho, con extremo del tubo pleural en región apical, No se aprecia derrame pleural. Leve enfisema de la pared torácica. Sutura y cambios postquirúrgicos en el lóbulo inferior derecho. Engrosamiento pleuroparenquimatoso irregular y con algunas calcificaciones en hemitórax izquierdo, que pareciera estar en contexto de pleurodesis. Vía aérea central principal permeable. Corazón de tamaño normal. Pericardio fino, sin derrame. Grandes vasos mediastínicos de calibre y trayecto conservados. Numerosos linfonodos mediastínicos menores de 10 mm. Linfonodo periesofágico de 6 mm. Esqueleto torácico sin lesiones destructivas evidentes. En segmentos visibles del abdomen se aprecia edema periportal y dilatación de la vía biliar intrahepática.
IMPRESIÓN: Enfermedad pulmonar quística, con las características de histiocitosis de Langerhans Leve neumotórax derecho. Cambios postquirúrgicos del pulmón derecho y pleurodesis izquierda.